Informe de TC de tórax

Descripción de hallazgos:
Tráquea y bronquios principales permeables. No se observa foco de condensación. Nódulo pulmonar de 4 mm en segmento basal posterior del LID. (Imagen 256). Imagen quística de 7mm en segmento basal lateral del LII (Imagen 220), inespecífica. Opacidades lineares y reticulares subpleurales en las bases pulmonares que persisten en decúbito prono, asociadas a discreta dilatación bronquiolar. No se observa panalización. Superficie pleural y pericárdica sin alteraciones. Grandes vasos mediastínicos de grosor y trayecto normal. Corazón de tamaño normal. No se observa linfonodos mediastínicos ni hiliares aumentados de tamaño. No se observa lesiones óseas infiltrativas ni traumáticas. Cambios degenerativos en columna dorsal. Pequeña hernia hiatal. La vesícula biliar no se define en este examen, sólo se observa una imagen lineal que puede corresponder a la vesícula colapsada con una calcificación en el lecho vesicular con aspecto de un cálculo.

Impresión:
Signos de enfermedad pulmonar difusa inicial. Pequeño nódulo pulmonar en lóbulo inferior derecho, inespecífico.